Hallazgos:
Cambios postquirúrgicos de segmentectomía basal de lóbulo inferior izquierdo, con dilatación bronquial cilíndrica, incurvación de las estructuras broncovasculares y algunas imágenes de condensación - atelectasia en el lóbulo inferior izquierdo y en la língula, una de ellas de morfología nodular adyacente al plano de sutura, de 35 mm. Árbol traqueo-bronquial principal permeable con secreción mucosa a nivel de bronquio fuente derecho y engrosamiento parietal difuso. Han aparecido nódulos centrolobulillares, algunos con morfología de “árbol en brote” que comprometen lóbulo medio y lóbulo inferior derecho, asociados a pequeño foco de condensación periférico en el segmento medial del lóbulo medio. Se ha resuelto área de vidrio esmerilado en segmento basal posterior del lóbulo inferior derecho. Atelectasias en língula y lóbulo medio. Moderado enfisema centrolobulillar y leve enfisema paraseptal de predominio de lóbulos superiores. Mínimo derrame pleural a izquierda. Pericardio sin alteraciones. Corazón de tamaño aumentado, por dilatación del VI. Grandes vasos mediastínicos de trayecto y calibre normal. El tronco de la arteria pulmonar mide 28 mm. Ateromatosis aorto-coronaria. Placas de ateroma parcialmente calcificadas en los troncos principales del abdomen, destacando compromiso de aproximadamente 50% de calibre del lumen de la arteria mesentérica superior. No observo linfonodos mediastínicos mayores a 10 mm. Esqueleto torácico sin lesiones de aspecto destructivas. Espondilosis dorsal. Pequeña malformación vascular arterial de aproximadamente 10 mm en el plano muscular supraescapular derecho. Nódulos hipodensos tiroideos bilaterales.

Impresión diagnóstica:
Focos de condensación - atelectasia basales izquierdos, que pueden estar en contexto postquirúrgico. Mínimo derrame pleural izquierdo. Signos de bronquiolitis infecciosa de lóbulo medio y lóbulo inferior derecho y pequeño foco de relleno alveolar del lóbulo medio. Enfisema pulmonar moderado. Ateromatosis aorto-coronaria. Pequeños nódulos tiroideos bilaterales.